Informe de TC de tórax
Descripción de hallazgos: Análisis de aurícula izquierda y venas pulmonares: Las medidas de la aurícula izquierda son 54 x 50 mm. Se observa cuatro venas pulmonares que desembocan en la aurícula izquierda, dos a cada lado. La medida del ostium y la distancia entre el ostium y la primera rama de cada vena pulmonar son las siguientes: VPSD VPID VPSI VPII Medida del ostium (mm) 23 x 21 19 x 19 17 x 17 15 x 17 Distancia entre el ostium y la primera rama (mm) 13 7 15 17 La vena pulmonar inferior derecha es la más cercana al esófago, encontrándose a 3 mm de éste. Análisis del ventrículo izquierdo: El ventrículo izquierdo en 4 cámaras tiene un diámetro diastólico de 48 mm y sistólico de 41 mm. La pared septal mide 10 mm y la pared lateral 12 mm. FE (%) VFD (mL) VFS (mL) Gasto cardiaco (L/min) Masa (gr) 52 136 65 4,12 192 La impregnación del medio de contraste es homogénea, sin focos de hipodensidad. El tracto de salida del ventrículo izquierdo es normal. Válvula aórtica de grosor conservado. Leve engrosamiento del velo anterior de la válvula mitral. Las medidas de la raíz aortica son las siguientes: · Anillo valvular: 23 mm · Región sinusal: 32 mm · Unión sino-tubular: 28 mm · Aorta ascendente: 30 mm El nacimiento de las arterias coronarias es normal. La dominancia es derecha. El tronco de la arteria pulmonar mide 25 mm.
Impresión: Función ventricular izquierda conservada. Examen sin hallazgos patológicos.